Tomografía computada de tórax
Hallazgos: Tráquea y bronquios permeables, de calibre conservado. Parénquima pulmonar de estructura normal. Nódulo de 7 mm. en el segmento medial del lóbulo medio. Nódulo de 3 mm. en el segmento lateral. Nódulo de 3 mm. en el segmento superior del lóbulo inferior derecho. Nódulo de 5 mm. en el segmento basal lateral del lóbulo inferior izquierdo. Nódulo de 3 mm. en el segmento basal posterior del lóbulo inferior izquierdo. No se observan focos de condensación. No se observa derrame pleural. Grandes vasos de trayecto y calibre conservado. Corazón de tamaño normal. Pericardio sin alteraciones . Linfonodos hiliares y mediastínicos de tamaño normal. No se observan lesiones óseas.
Impresión: Nódulos pulmonares bilaterales de naturaleza indeterminada.